Descripción de hallazgos:
Leve artefacto de movimiento respiratorio. Aorta torácica de calibre conservado, sin imágenes parietales espontáneamente hiperdensas ni flap de disección. Como variante anatómica, se observa arteria subclavia derecha aberrante. Orígenes de los troncos supraaórticos, tronco celíaco, arteria mesentérica superior y arterias renales de calibre conservado y permeables. Tronco de la arteria pulmonar de calibre normal. No se observa defectos de llene sugerentes de trombos en ramas principales. Vena intercostal superior izquierda también como variante anatómica. Corazón de tamaño conservado. Linfonodos mediastínicos de tamaño normal. Vía aérea principal permeable. No se observan focos de condensación. Numerosos nódulos pulmonares bilaterales de hasta 5 mm. No se observa derrame pleural.

Impresión:
Nódulos pulmonares bilaterales de naturaleza indeterminada, que pueden corresponder a implantes secundarios.